TOMOGRAFÍA COMPUTADA DE TÓRAX

HALLAZGOS:
Árbol traqueo bronquial principal permeable. Atelectasia parcial del LII, de menor magnitud que en examen previo. Opacidades en vidrio esmerilado pulmonares bilaterales, mayores a derecha, de distribución en parche, asociadas a un patrón de atenuación en mosaico, principalmente a nivel basal derecho, con áreas de hipoatenuación que se acentúan escasamente en los cortes espirativos. No se observa nódulos sospechosos. Pequeños nódulos pulmonares menores de 4 mm, algunos calcificados bilaterales. Pequeño foco de lleno alveolar periférico en el segmento lingular superior, inespecífico. Finas densidades reticulares periféricas pulmonares aisladas. No se observa derrame pleural. Leve derrame pericárdico, de discreta mayor cuantía. Corazón de tamaño aumentado. Calcificaciones de arterias coronarias. Aorta de calibre conservado, con calcificaciones parietales marginales y de troncos supraaórticos. Arteria pulmonar aumentada de calibre, mide 32 mm en su origen, asociado a aumento del tamaño de arteria inter lobar y sus ramas principales. Adenopatías mediastínicas paratraqueales inferiores bilaterales, la de mayor tamaño mide 11 mm y linfonodos calcificados hiliares bilaterales, presentes en examen previo. Esqueleto torácico sin lesiones traumáticas ni infiltrativas evidentes.

IMPRESIÓN DIAGNÓSTICA:
Signos tomográficos de hipertensión pulmonar. Adenopatías mediastínicas. Cardiomegalia y leve derrame pericárdico. Ateromatosis aórtica y de arterias coronarias.